Informe de TC de tórax
Hallazgos: Tráquea y bronquios principales permeables. Grandes vasos mediastínicos de trayecto y calibre normales. Corazón de tamaño normal. Pericardio fino. No se observan linfonodos mediastínicos aumentados de tamaño. Pequeñas placas calcificadas en aorta descendente, raíz aórtica y origen de la arteria subclavia izquierda. Pequeño foco de condensación periférico en el segmento medial del lóbulo medio. No se observa derrame pleural. Finas densidades lineales de aspecto residual en el segmento lingular inferior. No se observan nódulos pulmonares sospechosos. Pequeños nódulos pulmonares calcificados bilaterales.
Impresión: Pequeño foco de condensación periférico en el segmento medial del lóbulo medio, posiblemente foco neumónico organizado residual.